Tomografía computada de tórax
Hallazgos: Tráquea y bronquios permeables, de calibre conservado. Parénquima pulmonar de estructura normal, sin focos de condensación ni nódulos sospechosos. Grandes vasos de trayecto y calibre normal. Calcificaciones en el cayado aórtico, aorta descendente y arterias coronarias. Calcificaciones valvulares aórticas. Corazón de tamaño normal. Pericardio sin alteraciones. Linfonodos hiliares y mediastínicos normales.
Impresión: Arterio-esclerosis aórtica y coronaria. Valvulopatía aórtica.